TC de tórax

Hallazgos:
Tráquea y bronquios principales permeables. Secreciones traqueales y bronquiales. No se observa focos de condensación. Nódulo sólido de 3 mm del segmento basal posterior del LID (imagen 248) y otro de 2 mm endobronquiolar en el segmento apicoposterior del LSI (imagen 89). Nódulo sólido paracisural de morfología poligonal de 4 mm en el LM (imagen 167), con aspecto de linfonodo intrapulmonar. No se observa derrame pleural. Grandes vasos mediastínicos de calibre habitual. Mínima ateromatosis aórtica. Reservorio de quimioterapia en tejido celular subcutáneo prepectoral izquierdo con extremo distal en vena cava superior. No se observa linfonodos mediastínicos aumentados de tamaño. Corazón de tamaño normal, sin derrame pericárdico. Calcificaciones coronarias. Tiroides aumentada de tamaño, con nódulos bilaterales, el de mayor tamaño mide 7 mm a izquierda. Estructura ósea sin lesiones de aspecto agresivo. Secuela de fractura costal derecha. Calcificaciones adyacentes a las articulaciones glenohumerales.

Impresión:
Pequeños nódulos pulmonares (2), indeterminados. Ateromatosis aortocoronaria. Bocio nodular.